Tomografía computada de tórax
Hallazgos: Vía aérea principal permeable, bronquio traqueal para el lóbulo superior derecho. Bronquiectasia varicosa focal en el segmento basal anterior del lóbulo inferior derecho, discreto engrosamiento parietal bronquial difuso y mínima dilatación bronquial basal izquierda. No se observa focos de condensación. Patrón de atenuación en mosaico pulmonar bilateral con áreas de atrapamiento aéreo en espiración. No se observa nódulos de carácter sospechoso ni derrame pleural. No hay representación de la vena yugular interna derecha. Restantes vasos del mediastino permeables y de calibre conservado, algunas placas de ateroma no calcificadas en aorta descendente. Tiroides aumentada de tamaño, con nódulos hipodensos bilaterales. No se observa adenopatías. Pequeña hernia hiatal. Reservorio de quimioterapia subcutáneo en región pectoral derecha, con extremo de catéter en vena cava superior.
Impresión: Sin evidencia de diseminación secundaria. Algunos signos sugerentes de bronquiolitis constrictiva. Secuela de trombosis venosa yugular interna derecha. Bocio nodular. Ateromatosis aórtica.